Informe de TC de tórax

Hallazgos:
Aorta torácica de calibre y trayecto conservados en todos sus segmentos. Arteria carótida común izquierda con origen en tronco arterial braquiocefálico como variante anatómica. Medidas de la aorta: Segmento Medida (mm) Anillo valvular aórtico 22 Porción sinusal 37 Unión sino-tubular 27 Aorta ascendente proximal 37 Aorta ascendente distal 33 Arco aórtico transverso 26 Arco aórtico distal 24 Istmo 21 Aorta descendente 21 Aorta infradiafragmática 19 Aorta a la altura del tronco celíaco 19 Aorta a la altura de la arteria mesentérica superior 18 Aorta a la altura de las arterias renales 15 Aorta infrarrenal 14 La relación aorta ascendente y un descendente es de 1. 8 Tronco de la arteria pulmonar de 26 mm de diámetro. Corazón de tamaño normal. Válvula aórtica tricúspide. Linfonodos mediastínicos de tamaño normal. Linfonodos calcificados paratraqueales inferiores e hiliares derechos. Superficies pleurales y pericardio sin alteraciones. Árbol traqueo-bronquial principal permeable. Pulmones adecuadamente insuflados, sin imágenes de condensación ni nódulos. Esqueleto torácico sin lesiones.

Impresión:
Dilatación de aorta ascendente sin signos de complicación.